Descripción de hallazgos:
Tráquea y bronquios principales permeables. No se identifican focos de condensación ni nódulos pulmonares. No se observa derrame pleural ni pericárdico. Corazón de tamaño normal. Grandes vasos mediastínicos permeables y de calibre conservado. No se identifican linfonodos mediastínicos, hiliares ni axilares aumentados de tamaño. Glándula tiroides aumentada de tamaño. No se observan lesiones óseas traumáticas ni infiltrativas. Nódulos de Schmörl en columna dorsal media e inferior.

Impresión:
Bocio difuso.